Hallazgos: Se logra adecuado contraste a nivel de arteria pulmonar y sus ramas segmentarias. Se identifica defectos de llene endoluminales compatibles con trombos que comprometen ambas arterias interlobares de forma parcial, y a ramas segmentarias posterior, apical y anterior del LSD, segmento posterior basal del LID y posterior basal del LII. Arteria pulmonar de calibre normal, mide hasta 23 mm de diámetro máximo. La relación ventrículo derecho - ventrículo izquierdo es menor a 1 y no se observa desviación del tabique interventricular hacia la izquierda. Aorta toráxica y troncos arteriales supra aórticos de calibre normal. Placas ateromatosas calcificadas en aorta torácica. Corazón de tamaño normal, sin derrame pericardico. Árbol tráqueo-bronquial principal de calibre normal y permeable. Pulmones bien insuflados, sin condensación. Imagen quística aerea de 13mm en el segmento anterior del lóbulo superior derecho. En la base pulmonar izquierda se observa opacidad de 30 x 16mm, adyacente al plano diafragmatico, en segmento basal lateral, con una pequeña calcificación. No hay derrame pleural ni neumotórax. No se observa linfonodos mediastínicos mayores a 10 mm. Espondilosis dorsal multisegmentaria.
Impresión: Tromboembolismo pulmonar multisegmentario, bilateral, sin signos de sobrecarga ventricular derecha. Opacidad basal izquierda inespec{ifica, podr{ia ser secuelar. Ateromatosis cálcica de aorta torácica.